Descripción de hallazgos:
Lobectomía superior derecha, sin evidencia de proliferación en torno al muñón. Tráquea y bronquios principales permeables, el derecho presenta un tramo de disminución de calibre, en que se encuentra parcialmente ocupado por material hipodenso. Engrosamiento difuso de las paredes bronquiales de ambos lóbulos inferiores mayor a derecha, asociado a numerosas opacidades centrolobulillares en árbol en brote de predominio en lóbulo inferior derecho, opacidad mal delimitada en vidrio esmerilado basal del lóbulo inferior izquierdo. Múltiples nódulos subpleurales en lóbulo inferior derecho (imagen 86, 90,98, 101 ) de hasta 8 mm, posiblemente linfonodos intrapulmonares. El lóbulo inferior izquierdo donde existe una imagen de similares características (imagen 92). Mediastino desplazado a la derecha, no se observan ganglios mayores de 10 mm. Calcificaciones de la aorta torácica y arterias coronarias. Corazón de tamaño normal. Pericardio fino y sin derrame. En ventana ósea sólo se observa cambios degenerativos de la columna dorsal baja.

Impresión:
Aspecto de bronquiolitis exudativa de predominio en ambos lóbulos inferiores mayor derecha. Disminución de calibre del bronquio derecho, que puede corresponder a secreciones, no se puede descartar proliferación tisular, que sugiere evaluar con tomografía contrastada una vez resulto el cuadro agudo. Nódulos subpleurales con respecto a linfonodos en ambos lóbulos inferiores. Ateromatosis aórtica y coronaria.